Descripción de hallazgos:
Tráquea y bronquios permeables. Leve cantidad de secreciones en la tráquea. Pulmones hipoinsuflados. Derrame pleural derecho leve. Catéter de drenaje en la región basal del hemitórax. Condensación atelectásica en el lóbulo inferior derecho. Importante derrame pleural izquierdo de aspecto hemático que rechaza y comprime el parénquima pulmonar adyacente y el diafragma. Leve desviación del mediastino al lado contra lateral. Atelectasia del lóbulo inferior izquierdo y língula. Grandes vasos de trayecto y calibre conservado. Ateroesclerosis aórtica y de arterias coronarias. Cirugía de revascularización miocárdica. Corazón aumentado de tamaño. Leve cantidad de líquido pericárdico. Linfonodos mediastínicos aumentados de tamaño de hasta 10 mm de diámetro. No se identifican evidentes lesiones óseas. Suturas metálicas esternales.

Impresión:
Importante hemotórax izquierdo con leve desviación del mediastino y compresión del parénquima adyacente. Leve derrame pleural derecho y condensación atelectásica en el lóbulo inferior derecho. Cardiopatía coronaria.